Informe de TC de tórax

Hallazgos:
Aorta permeable. No se observa flap de disección, hematoma intramural ni cambios inflamatorios perivasculares. Ateromatosis marginal en el tronco braquiocefálico. Ateromatosis aórtica a nivel de tronco celíaco, arteria mesentérica superior y arterias renales. Orígenes de los troncos supraaórticos, tronco celíaco, arteria mesentérica superior y arterias renales permeables. El origen de las arterias coronarias es normal. Válvula aórtica tricúspide. Aorta torácica de calibre y trayecto conservados en todos sus segmentos. Medidas de la aorta: Segmento Medida (mm) Anillo valvular aórtico 24 x 20 Porción sinusal 32 x 31 x 29 Unión sino-tubular 28 x 29 Aorta ascendente proximal 33 x 36 Aorta ascendente distal 32 x 36 Arco aórtico transverso 30 x 30 Arco aórtico distal 26 x 24 Istmo 24 x 21 Aorta descendente 24 x 24 Aorta a la altura del tronco celíaco 21 x 19 Aorta a la altura de la arteria mesentérica superior 19 x 19 Aorta a la altura de las arterias renales 19 x 21 Aorta infrarrenal 17 x 18 Tronco de la arteria pulmonar de 24 mm de diámetro. Corazón de tamaño normal. No se observa derrame pericárdico ni trombos intracavitarios. Linfonodos mediastínicos de tamaño normal. Superficies pleurales y pericardio sin alteraciones. Árbol traqueo-bronquial principal permeable. Pulmones adecuadamente insuflados, sin imágenes de condensación. Nódulo pulmonar de 5 m en el segmento basal posterior del LID (imagen 173). Esqueleto torácico sin lesiones traumáticas ni infiltrativas. Pequeña hernia hiatal por deslizamiento.

Impresión:
Ateromatosis aortica abdominal mínima. Pequeño nódulo pulmonar derecho de naturaleza indeterminada. Pequeña hernia hiatal.